TC DE TÓRAX

ANTECEDENTES:
Aneurisma de aorta abdominal tratado con endoprótesis.

DESCRIPCIÓN DE HALLAZGOS:
Aorta torácica de trayecto y calibre conservado. La raíz aórtica mide 37 mm en la región sinusal, la aorta ascendente mide 35 mm y la descendente 28 mm. Placas de ateroma en la pared, sin signos de complicación. Endoprótesis de aorta abdominal con origen en la altura del hiato aórtico, sin evidencias de fugas. Troncos supraaórticos permeables. Ulcera aterosclerótica en la región proximal de la arteria subclavia izquierda con dilatación a este nivel de hasta 15 mm. Aterosclerosis de arterias coronarias. Corazón aumentado de tamaño, particularmente de las aurículas.

IMPRESIÓN DIAGNÓSTICA:
El tronco de la arteria pulmonar es de calibre normal, mide 25 mm. Tráquea y bronquios permeables, de calibre conservado. Parénquima pulmonar sin focos de condensación o nódulos sospechosos. No se observa derrame pleural. Suturas metálicas esternales. Impresión: Aterosclerosis aórtica y coronaria. Úlcera aterosclerótica y dilatación de la arteria subclavia izquierda proximal. Cardiomegalia.